Hallazgos: Engrosamiento de la mucosa traqueal subglótica con irregularidad del contorno, de aspecto ulcerado. El resto del árbol traqueobronquial no presenta alteraciones. Pulmones sin imágenes de condensación ni nódulos mayores de 4 mm. No se observa derrame pleural. No se observa linfonodos mediastínicos aumentados de tamaño. Corazón de tamaño normal. Grandes vasos mediastínicos de trayecto y calibre normal.